Informe de TC de tórax
Hallazgos: Árbol traqueo-bronquial principal permeable. No se observa focos de condensación ni nódulos sospechosos. De forma continua, sin evidencia de hernia diafragmática actual. Moderado derrame pleural izquierdo, de mayor cantidad que en estudio previo, su densidad es cercana a la del agua, no se observan nódulos o masas pleurales. Atelectasia pasiva de los segmentos basales del lóbulo inferior izquierdo. No se observa derrame pleural derecho. Superficie del pericardio sin alteraciones. Corazón de tamaño normal. Grandes vasos mediastínicos de calibre conservado. No se observan linfonodos mediastínicos mayores de 10 mm. Cambios postquirúrgicos de ascenso gástrico al tórax. No se observan lesiones óseas destructivas. Reservorio quimioterapia en región pectoral derecha con extremo distal en vena cava superior.
Impresión: Derrame pleural izquierdo de mayor cuantía, atelectasia pasiva del lóbulo inferior izquierdo asociada.